DESCRIPCIÓN DE HALLAZGOS: Aorta torácica de calibre y trayecto conservados en todos sus segmentos. Segmento Medida (mm) Anillo valvular aórtico 21 Porción sinusal 31 Unión sino-tubular 23 Aorta ascendente proximal 31 Aorta ascendente distal 29 Arco aórtico transverso 25 Arco aórtico distal 24 Istmo 24 Aorta descendente 24 Aorta a la altura del tronco celíaco 20 Medidas de la aorta: Tronco de la arteria pulmonar de 24 mm de diámetro. Corazón de tamaño normal. Linfonodos mediastínicos de tamaño normal. Superficies pleurales y pericardio sin alteraciones. Árbol traqueo-bronquial principal permeable. Opacidades en vidrio esmerilado con nódulos centrolobulillares con disposición en árbol en brote e imágenes de condensación difusas bilaterales, con compromiso de todos los segmentos pulmonares. Esqueleto torácico sin lesiones de aspecto residual.
IMPRESIÓN DIAGNÓSTICA: Opacidades en vidrio esmerilado con nódulos centrolobulillares en árbol en brote e imágenes de condensación difusas bilaterales, sugerentes de proceso inflamatorio-infeccioso siendo menos probable localizaciones secundarias. Se sugiere controlar según evolución clinica